INFORME DE TC DE TÓRAX

HALLAZGOS:
Moderado ascenso del hemidiafragma derecho. Árbol traqueo-bronquial principal permeable. Han disminuído los focos en vidrio esmerilado de lóbulos superiores, actualmente se evidencian opacidades irregulares apicales derechas. Atelectasia parcial de lóbulos inferiores. Enfisema centrolobulillar y paraseptal. No se observa neumotórax. Pericardio sin alteraciones. Derrame pleural bilateral leve, de menor cuantía que en examen previo. Ateromatosis aórtica y de troncos supraaórticos sin cambios. Corazón de tamaño normal. Calcificaciones en el plano valvular aórtico. Grandes vasos mediastínicos de trayecto y calibre normales. No se observan linfonodos mediastínicos aumentados de tamaño. Esqueleto torácico sin lesiones traumáticas ni infiltrativas evidentes. Catéter venoso central derecho con extremo en vena cava superior. Sonda enteral con extremo infradiafragmático. Signos de esófago-entero anastomosis. Colección perianastomótica hidroaérea esofágica distal izquierda con catéter de drenaje bien situado. En imágenes de abdomen superior se observa un defecto cuneiforme en el polo superior del bazo sugerente de infarto.

IMPRESIÓN DIAGNÓSTICA:
Derrame pleural leve bilateral, de menor cuantía que en examen previo. Atelectasia parcial de lóbulos inferiores. Disminución de focos en vidrio esmerilado, posiblemente de origen inflamatorio. Colección perianastomótica hidroaérea esofágica distal izquierda con catéter de drenaje bien situado. Enfisema centrolobulillar y paraseptal. Ateromatosis aórtica y de troncos supraaórticos. Infarto esplénico.